Hallazgos: Leve neumotórax derecho. Tronco de la arteria pulmonar, arco aórtico y vasos supra aórticos de calibre normal. Vía venosa central yugular derecha, con su extremo distal en vena cava superior. Tráquea de calibre conservado y permeable. Oclusión con contenido hipodenso de los bronquios para los segmentos basales izquierdos asociado a atelectasia del lóbulo inferior izquierdo. Atelectasia del segmento basal posterior derecho. En el segmento lingular inferior se observa pequeña área de opacidad en vidrio esmerilado periférica. Corazón de tamaño normal. No se observa derrame pericárdico. No se observa adenopatías mediastínicas. No se observa derrame pleural. Enfisema de partes blandas de la pared torácica inferior derecha. Colección hidroaerea perirrenal derecha.
Impresión: Leve neumotórax derecho. Oclusión con densidad de partes blandas, más probablemente secundario a tapón mucoso en los bronquios segmentarios basales izquierdos con atelectasia secundaria. Atelectasia del segmento basal posterior derecha. Pequeño foco en vidrio esmerilado izquierdo, de características inespecíficas. Colección hidroaerea perirrenal derecha.